TC de tórax
Descripción de hallazgos: Árbol traqueobronquial principal permeable. Pulmones bien insuflados, no se observan focos de condensación, ni nódulos mayores a 4 mm. Nódulo subpleural poligonal compatible con linfonodo en segmento lateral de lóbulo medio. Bula subpleural de 24 mm en segmento basal lateral de lóbulo inferior izquierdo. Banda atelectásica basal derecha. Superficies pleurales y pericardio sin alteraciones. Corazón de tamaño en límites normales. Aorta con placas de ateroma calcificadas. Grandes vasos mediastínicos de trayecto normal. Tronco de arteria pulmonar mide 35 mm. No se observan linfonodos mediastínicos aumentados de tamaño. Cambios degenerativos en columna dorsal. Acuñamiento del cuerpo de T11. No se observan lesiones infiltrativas. Hígado con lóbulo izquierdo y caudado levemente aumentados de tamaño, de bordes romos. Pequeña hernia hiatal. Imagen de aspecto quístico renal izquierda. En el arco anterior de la tercera costilla derecha se observa una irregularidad de la cortical sugerente de fractura no desplazada en consolidación.
Impresión: Signos de hipertensión pulmonar. Acuñamiento de T11. Fractura no reciente costal derecha. Hígado de bordes romos, se sugiere descartar daño hepático. Pequeña hernia hiatal.